Descripción de hallazgos: Árbol tráqueo-bronquial principal permeable. Pequeño traqueocele posterolateral derecho. No se observa focos de condensación. Dos nódulos pulmonares completamente calcificados de 2 mm ubicados en segmento posterior del lóbulo superior y segmento superior del lóbulo inferior a derecha, benignos. Pequeña banda atelectásica de lóbulo medio. No se observa derrame pleural ni neumotórax. Grandes vasos mediastínicos de trayecto y calibre normales. Corazón de tamaño normal. No se observa linfonodos mediastínicos aumentados de tamaño. Prótesis mamarias bilaterales.
Impresión: Examen sin hallazgos significativos.